TC de tórax
Hallazgos: Los pequeños nódulos y opacidades peribronquiolares en control no han variado, salvo el del segmento apicoposterior del LSI que desapareció. Han aparecido algunas pequeñas opacidades en vidrio esmerilado peribronquiolares o centrolobulillares en el LSD y LII. Persiste el discreto aumento de grosor de las paredes bronquiales. Enfisema paraseptal bilateral moderado, sin cambios. El engrosamiento parietal de un enfisema paraseptal del segmento posterior del lóbulo superior derecho no presenta cambios (imagen 102). Discretas opacidades reticulares subpleurales, de predominio basal. Corazón de tamaño normal. Grandes vasos mediastínicos de calibre conservados. Ateromatosis de vasos supraaórticos, aorta y arterias coronarias. No se observa adenopatías.
Impresión: Pequeños nodulos pulmonares inespecíficos, estables en tamaño. Opacidades peribronquiolares y centrolobulillares de aspecto inflamatorio (desaparecen algunas y aparecen otras). Enfisema pulmonar moderado. Ateromatosis aortocoronaria.